Descripción de hallazgos:
Vía aérea principal permeable. No se observa focos de condensación. Nódulo sólido bien delimitado de 8 mm en el segmento apical del lóbulo superior derecho (imagen 39). No se observa derrame pleural. Grandes vasos mediastínicos permeables y de calibre conservado. Placas de ateroma parcialmente calcificadas aórticas. Corazón de tamaño normal. Extensas calcificaciones en el anillo mitral. Linfonodos mediastínicos de tamaño normal. Esqueleto torácico sin lesiones infiltrativas. Calcificaciones gruesas en las partes blandas perihumerales derechas.

Impresión diagnóstica:
Nódulo pulmonar derecho de naturaleza indeterminada. Ateromatosis aórtica.